TC de tórax
Hallazgos: Árbol tráqueo bronquial principal permeable. Pulmones sin imágenes de condensación ni nódulos mayores de 4 mm. No se observa derrame pleural. Corazón de tamaño normal. Pericardio sin alteraciones. Grandes vasos mediastínicos de trayecto y calibre normales. No se observa linfonodos mediastínicos aumentados de tamaño.
Impresión diagnóstica: Examen sin evidencias de diseminación secundaria en el tórax.